Tomografía computada de tórax
Descripción de hallazgos: Árbol traqueobronquial principal permeable. Pulmones sin imágenes de condensación ni nódulos sospechosos. Cisura accesoria de la vena ácigos como variante anatómica. Superficies pleural y pericardica sin alteraciones. Grandes vasos mediastínicos de trayecto y calibre normal. Corazón de tamaño normal. No se observan linfonodos mediastínicos aumentados de tamaño. Esqueleto torácico sin lesiones traumáticas ni destructivas. Reservorio de quimioterapia en región pectoral derecha con extremo distal del catéter en vena cava superior.
Impresión diagnóstica: Estudio sin evidencia de diseminación torácica de primario conocido.